Tomografía computada de tórax
Hallazgos: Via aérea central permeable. Grandes vasos mediastinicos de trayecto y calibre normales. No se observa linfonodos mediastínicos aumentados de tamaño. No se observa focos de condensación. Pequeño derrame pleural basal derecho y tenues opacidades pulmonares subpleurales, de aspecto hipoventilatorio. Bandas atelectasicas en el lóbulo inferior derecho y lóbulo medio. No se observa linfonodos mediastínicos aumentados de tamaño. No se observa colecciones mediastínicas. Escaso gas en mediastino anterior. Acentuada escoliosis dorsal dextroconvexa.
Impresión: Derrame pleural derecho de escasa cuantía. Bandas atelectásicas basales. Minimo neumomediastino anterior.